TC de tórax
Antecedentes: TU renal en tratamiento.
Hallazgos: Vía aérea central permeable. Grandes vasos mediastínicos de calibre normal. Como variante anatómica se observa una arteria subclavia derecha aberrante. Nódulo pulmonar a nivel de la bifurcación del bronquio del segmento basal posterior del LII, de 15 mm de diámetro (medía 11 mm), obliterando un bronquio subsegmentario. Nódulo sólido de 3 mm de diámetro en el segmento basal anteromedial del lóbulo inferior izquierdo, estable en tamaño Las adenopatías hiliares izquierdas no presenta cambios significativos.
Impresión: Aumento de tamaño de nódulo pulmonar de lóbulo inferior izquierdo.